Hallazgos:
Árbol tráqueo-bronquial principal permeable. Grandes vasos mediastínicos de trayecto y calibre normales. Pulmones bien insuflados, sin sombras de condensación . No se identifica nódulo basal izquierdo antes descrito. Bandas atelectásicas pequeñas en lóbulos superior e inferior izquierdos. No se observa derrame pleural. Linfonodos paracardiacos sin variaciones, el mayor de ellos de 9 mm Corazón de tamaño normal.

Impresión diagnóstica:
Adenopatías paracardíacas. Resto del examen sin variaciones significativas.